Informe de TC de tórax

Hallazgos:
Permanecen sin cambios los nódulos pulmonares visibles en estudio del 3 de agosto del 2009. No se han agregado otros nódulos. No se observan signos de compromiso intersticial ni focos de condensación. En el mediastino los grandes vasos presentan configuración y calibre conservado. No se observan linfonodos hiliares o mediastínicos aumentados de tamaño. Corazón de tamaño normal.

Impresión:
Nódulos pulmonares bilaterales, sin cambios al comparar con estudio previo.